TC de tórax
Hallazgos: Moderado derrame pleural bilateral asociado a atelectasia pasiva de los lóbulos inferiores y parcial en el segmento lingular. Sonda de esofagostomía ingresando por región cervical izquierda, con extremo distal a la altura de la carina. Esófago colapsado. Escaso neumomediastino anterior, menor que en estudio previo. Catéteres de drenaje ingresando por región epigástrica, con extremos distales a nivel de la unión esófago-gástrica. No se identifican colecciones en el esófago distal a este control o en otra localización del mediastino. Resto del examen sin cambios.